TC de tórax

Hallazgos:
Árbol traqueo-bronquial principal permeable. Pulmones adecuadamente insuflados, sin imágenes de condensación. 2 nódulos paracisurales de 4 mm derecho (imagen 182) e izquierdo (imagen 148), con características de linfonodos típicos, benignos. Superficies pleurales y pericardio sin alteraciones. Corazón de tamaño normal. Grandes vasos mediastínicos de trayecto y calibre normales. No se observan linfonodos mediastínicos sobre 10 mm. Esqueleto torácico sin lesiones destructivas o infiltrativas evidentes.

Impresión diagnóstica:
Examen sin hallazgos patológicos.